Hallazgos:
Árbol traqueo-bronquial principal permeable. Artefacto por movimiento respiratorio hacia las bases pulmonares. No se observan focos de condensación ni nódulos sospechosos. Derrame pleural bilateral, laminar. Leve derrame pericárdico. Corazón de tamaño normal. Grandes vasos mediastínicos de trayecto y calibre de normales. No se observa linfonodos mediastínicos aumentados de tamaño. Esqueleto torácico sin lesiones traumáticas ni destructivas.

Impresión:
Derrame pleural laminar bilateral y leve derrame pericárdico.